TC de tórax

Hallazgos:
Examen técnicamente adecuado, con buena opacificación de la arteria pulmonar y sus ramas. Se observan defectos de llene en el árbol arterial pulmonar compatibles con trombos en las arterias bronquial derecha previo a la división de su ramas para los segmentos superiores con extensión hasta la rama para el bronquio intermedio y los segmentos basales ipsilaterales. A izquierda se observan trombos para las ramas los segmentos del LSI y lingulares. Tronco de la arteria pulmonar de 29 mm de diámetro. Cámaras cardiacas aumentadas de tamaño, con relación VD/VI < 1. Placas calcificadas en arco y porción descendente de la aorta torácica. Vasos supraaórticos tortuosos. No se observan linfonodos mediastínicos aumentados de tamaño. Pericardio sin alteraciones. Árbol traqueo-bronquial principal permeable, con engrosamiento bronquial difuso y algunas bronquielectasias en el LSD. Pulmones hipo insuflados. Foco de condensación periférico de base pleural en el segmento posterior del lóbulo superior derecho. Opacidad difusa en vidrio esmerilado de predominio en ambas basas pulmonares. Esqueleto torácico sin lesiones traumáticas ni infiltrativas evidentes. Nódulos tiroideos que se sugiere estudiar con ecografía.

Impresión:
Tromboembolismo pulmonar bilateral según lo descrito, sin signos de sobrecarga ventricular derecha, de aspecto reciente. Se avisa a medico de turno. Foco de condensación del LSD. Cardiomegalia.. Ateromatosis aórtica.